TC de tórax
Hallazgos: Examen técnicamente adecuado con buena opacificación de la arteria pulmonar y sus ramas. Defectos de llenado centrales que comprometen ramas subsegmentarias basales laterales y anteriores de LID y basal anteromediales del LII. Tronco de la arteria pulmonar mide 28 mm. Aorta de calibre normal. Mínima ateromatosis en aorta descendente. Cámaras cardíacas de tamaño conservado, con relación VD/VI < a 1. Pericardio fino. No se observa adenopatías mediastínicas. Hernia hiatal con ascenso del fondo y parte del cuerpo gástrico al tórax, sin signos de complicación. Superficies pleurales sin alteraciones. Vía aérea central permeable. Enfisema paraseptal substancial y trazas de centroacinar. Pequeños nódulos centrolobulillares en vidrio esmerilado de predominio en lóbulos superiores. No se observa nódulos sospechosos evidentes. Foco de condensación periférico contacta la pleural y la cisura en segmento anterior del LID. Tenue vidrio esmerilado periférico anteromedial del LII. Atelectasias subsegmentarias en ambos lóbulos inferiores, LM y língula. No hay evidencia de lesiones óseas de aspecto agresivo. Disminución de la densidad hepática.
Impresión diagnóstica: Tromboembolismo pulmonar subsegmetario bibasal de aspecto agudo y sin signos de sobrecarga derecha. Pequeño foco de condensación basal anterior del lóbulo inferior derecho sugerente de infarto pulmonar. Enfisema pulmonar y signos de bronquiolitis respiratoria asociada al hábito tabáquico. Discreta ateromatosis aórtica. Hernia hiatal sin signos de complicación. Esteatosis hepática difusa.